Tomografía computada de tórax
Hallazgos: Árbol traqueo-bronquial principal permeable. No se observa focos de condensación. Algunos pequeños nódulos calcificados de hasta 2 mm, benignos en ambos campos pulmonares. Nódulo subpleural sólido de 4 mm en segmento lateral de lóbulo medio (imagen 209). Bandas atelectásicas en ambas bases pulmonares. No se observa derrame pleural ni pericárdico. Corazón de tamaño normal. Vasos supraaórticos de configuración normal. Calcificaciones en ambas coronarias y en aorta torácica. No se observa linfonodos mediastínicos aumentados de tamaño. No se observa lesiones traumáticas ni destructivas en esqueleto torácico. Pequeña solución de continuidad del plano dermo-epidérmico de la región pectoral izquierda. Múltiples imágenes litiásicas en vesícula biliar. Hígado con lóbulo caudado e izquierdo prominente, de bordes irregulares, en cuyo segmento VII se identifica lesión focal de 38 mm de diámetro que impresiona tener pseudocápsula. Vena porta de 17 mm de diámetro. Bazo de aproximadamente 15 cm de diámetro en su eje longitudinal.
Impresión diagnóstica: Nódulo pulmonar en lóbulo medio, inespecífico. Ateromatosis aortocoronaria. Daño hepático crónico con signos de hipertensión portal. Lesión focal hepática, posiblemente hepatocarcinoma. Colelitiasis.